TC DE TÓRAX
HALLAZGOS: Vía aérea principal permeable. Tubo traqueal con extremo a 23 mm de la carina. Se ha agregado engrosamiento bronquial y secreciones bronquiales más evidente en el lóbulo inferior izquierdo, no presentes en los exámenes previos y han aparecido focos de relleno alveolar en el lóbulo inferior derecho y francos focos de condensación en el lóbulo inferior izquierdo. Los focos de vidrio esmerilado presentan pocas variaciones. No se observa derrame pleural ni neumotórax. Estructuras del mediastino sin variaciones. Sonda enteral avanzada a abdomen. Marcados cambios degenerativos en articulación glenohumeral derecha.
IMPRESIÓN: Aumento del compromiso pulmonar con aparición de focos de condensación bilaterales, mayor a izquierda y signos inflamatorios bronquiales que hacen sospechar una infección sobreagregada.